Informe de TC de tórax

Hallazgos:
Se logra adecuado contraste a nivel de arteria pulmonar y ramas segmentarias. No se observan defectos de llene sugerentes de trombos. Arteria pulmonar a nivel de la bifurcación de calibre aumentado, mide hasta 32,5 mm. Cámaras cardiacas de tamaño aumentado, sin desviación de septo y con relación VD/VI menor a 1. Árbol tráqueo-bronquial principal permeable. Grandes vasos mediastínicos de trayecto normal. Aorta con calcificaciones parietales y calcificación de la comisura valvular. Pulmones bien insuflados , opacidades mal delimitadas en vidrio esmerilado en lóbulos superiores. Derrame pleural bilateral mayor a derecha con derrame intracisural asociado. No se observa linfonodos mediastínicos aumentados de tamaño. Lesiones focales hipodensas hepáticas, leve ascitis perihepatica.

Impresión:
Examen negativo para tromboembolismo pulmonar. Cardiomegalia. Signos sugerente de hipertensión pulmonar. Signos de esclerosis valvular aortica, se sugiere caracterizar con ecocardiografia. Derrame pleural bilateral, mayor derecha. Leve ascitis, lesiones focales hepaticas sugerentes de quistes.